TC de tórax
Hallazgos: Tubo traqueal con extremo distal insinuándose en bronquio principal derecho. Condensación y atelectasia completa del lóbulo inferior izquierdo con secreciones en bronquios subsegmentarios. Pequeña área de menor perfusión en el pulmón izquierdo que puede ser de origen inflamatorio. Atelectasias subpleurales y leve condensación en el lóbulo inferior derecho. Tenues opacidades en vidrio esmerilado en el lóbulo superior izquierdo. Superficies pleurales sin alteraciones. Grandes vasos mediastínicos de calibre normal. Ateromatosis aórtica y coronaria. No se observan trombos en la circulación pulmonar. Corazón de tamaño normal. No se observa líquido pericárdico. No identifico linfonodos aumentados de tamaño. Nódulos tiroideos bilaterales, el mayor de ellos de 10 mm en el lóbulo tiroideo izquierdo. Catéter venoso yugular derecho con extremo distal en vena cava superior. Leve espondilosis dorsal. No se identifican lesiones óseas de aspecto agresivo.
Impresión: Extensa condensación con atelectasia en el lóbulo inferior izquierdo y atelectasias basales posteriores derechas con leve condensación, hallazgos concordantes con el antecedente de aspiración. Tubo traqueal en posición baja.